TC de tórax

Descripción de hallazgos:
Examen técnicamente adecuado, con buena opacificación de la arteria pulmonar y sus ramas. No se observan defectos de llene en el árbol arterial pulmonar compatibles con trombos. Tronco de la arteria pulmonar de 28 mm de diámetro. Relación VD/VI < 1. Ambos valores en rango normal. Grandes vasos mediastínicos sin alteraciones. Corazón de tamaño normal. No se observa derrame pericárdico. Linfonodos mediastínicos de tamaño conservado. Sonda enteral avanzada a abdomen. Leve derrame pleural bilateral, mayor a izquierda. Árbol traqueo-bronquial principal permeable. Focos de condensación en lóbulos inferiores. Finas bandas atelectásicas bilaterales. Esqueleto torácico sin alteraciones significativas.

Impresión:
Examen sin evidencias de tromboembolismo pulmonar. Focos de condensación en lóbulos inferiores. Leve derrame pleural bilateral.